TC de tórax

Hallazgos:
Examen técnicamente adecuado, con buena opacificación de la arteria pulmonar y sus ramas. No se observan defectos de llene en el árbol arterial pulmonar compatibles con trombos. Tronco de la arteria pulmonar de 33 mm de diámetro. Aumento del diámetro de cámaras cardiacas derechas. No se observan linfonodos mediastínicos aumentados de tamaño. Superficies pleurales y pericardio sin alteraciones. Árbol traqueo-bronquial principal permeable. Pulmones adecuadamente insuflados, sin imágenes de condensación ni nódulos. Esqueleto torácico sin lesiones óseas traumáticas ni destructivas evidentes.

Impresión diagnóstica:
Examen sin evidencias de tromboembolismo pulmonar. Algunos hallazgos que pueden estar en contexto de hipertensión pulmonar, correlacionar con clínica.